Tomografía computada de tórax
Descripción de hallazgos: Árbol tráqueo bronquial principal permeable. Presencia de retículo intralobulillar y patrón septal de distribución subpleural, con gradiente gradiente apico-basal, identificándose escasas bronquiolectasias por tracción en las regiones basales. No se observa áreas de panalización. No se observa focos de condensación ni nódulos pulmonares sospechosos.. No se identifica derrame pleural, con leve engrosamiento de la cisura mayor a derecha. Corazón de tamaño normal. Leve derrame pericárdico. Grandes vasos mediastínicos de trayecto y calibre conservado. Ateromatosis aórtica, de vasos supraaórticos y vasos coronarios. No se observa linfonodos mediastínicos mayores a 10 mm. No se observa lesiones óseas traumáticas ni destructivas. Pequeña hernia hiatal por deslizamiento.
Impresión: Signos de enfermedad pulmonar difusa leve, con algunos elementos de fibrosis. Pequeña hernia hiatal por deslizamiento. Ateromatosis aórtica, de vasos supraaórticos y coronarios. Leve derrame pericárdico.